Hallazgos:
Árbol tráqueo bronquial principal permeable. No se observa imágenes de condensación. Leve retículo intralobulillar subpleural de predominio en los lóbulos inferiores. Pequeños nódulos pulmonares de 3 mm. en el segmento posterior del lóbulo superior derecho (imagen 80), en el segmento basal medial del lóbulo inferior derecho paracisural de 5 mm (imagen 205), de 4 mm en el segmento lingular inferior (imagen 156), en el segmento basal antero-medial del lóbulo inferior izquierdo, de 5 mm (imagen 221), de 3 mm en el segmento basal lateral del lóbulo inferior izquierdo (imagen 201). Superficies pleurales y pericardio sin alteraciones. Corazón de tamaño normal. Grandes vasos mediastínicos de calibre y trayecto normal. Placas de ateroma hipodensas parietales aórticas y en el origen de los troncos supraaórticos. No se observa linfonodos mediastínicos, axilares, ni supraclaviculares aumentados de tamaño. Esqueleto torácico sin lesiones destructivas evidentes.

Impresión diagnóstica:
Nódulos pulmonares bilaterales, de naturaleza indeterminada. Signos de enfermedad pulmonar intersticial leve. Ateromatosis aórtica.